TC DE TÓRAX
DESCRIPCIÓN DE HALLAZGOS: Persiste en tráquea y bronquios principales el engrosamiento parietal focal de distribución difusa, con áreas de estenosis y calcificaciones parietales, con respeto de la membrana traqueal posterior, sin cambios significativos. Lobectomía de lóbulo superior derecho. Fibrosis cortical en el lobulo inferior derecho, posiblemente secuela de neumonitis actínica. Se han hecho evidentes varios nódulos pulmonares cavitados no mayores de 4-5 mm en el lóbulo inferior derecho y lobulo medio (imágenes 22, 34,37, 39, 56,64, 72 y 81). Nódulo solido de 5 mm en el lobulo medio (imagen 77) que en control previo era prácticamente imperceptible. Han aparecido engrosamientos nodulares en la superficie pleural a nivel del lóbulo medio (imagen 52, 64). Adenopatía en la cadena mamaria interna derecha de 12 mm No se observa derrame pleural. Corazón de tamaño normal. No se observa derrame pericardico. Grandes vasos mediastínicos sin cambios. Leve ateromatosis aórtica calcificada. Catéter de reservorio izquierdo, con su extremo distal en vena cava superior.
IMPRESIÓN: Pequeños nódulos pulmonares cavitados en el lóbulo inferior derecho, nódulo sólido en el lóbulo medio, engrosamientos nodulares de la superficie pleural y adenopatía de la cadena mamaria derecha, posiblemente localizaciones secundarias. Cambios post actínicos en el lobulo inferior derecho. Enfermedad difusa de la vía aérea principal estable.